Informe de TC de tórax

Descripción de hallazgos:
Árbol tráqueo-bronquial principal permeable. Grandes vasos mediastínicos de trayecto y calibre normal. Ateromatosis calcica aortica y coronaria. Pulmones hipoinsuflados, presentan áreas de fibrosis caracterizados por reticulo intralobulilllar, panal de abeja y bronquioloectasias por tracción, de predominio basal y periférico, con respeto relativo del seno costofrenico posterior izquierdo. Sin imágenes de condensación ni nódulos. Escaso enfisema paraseptal de lóbulos superiores. No se observa derrame pleural. No se observa linfonodos mediastínicos aumentados de tamaño. Corazón de tamaño normal. Alambres de cerclaje de esternotomía indemnes. Espondilosis dorsal asociado a signos de discopatia degenerativa.

Impresión:
Enfermedad pulmonar difusa fibrótica. Ateromatosis calcica coronaria y aortica.